Tomografía computada de tórax
Descripción de hallazgos: Tráquea y bronquio principal permeable. Aumento de grosor de las paredes bronquiales y bronquiectasias cilíndricas bilaterales, con numerosas imágenes de impactación mucosa de bronquios subsegmentarios y de la vía aérea periférica, sin cambios significativos (discreto aumento en algunas zonas y disminución en otras). En el segmento posterior del lóbulo superior derecho, ha aparecido un pequeño nódulo cavitado de 7 mm comunicado con la vía aérea (imagen 88) y dos nódulos cavitados ya visibles en examen previo actualmente se observan con su lumen parcialmente ocupado por contenido con densidad de partes blandas. No se observa derrame pleural. Corazón de tamaño normal Grandes vasos del mediastino de calibre normal. No se observa defecto de llene en ramas centrales de arteria pulmonar. No se observa dilatación de la arteria bronquial. No son. Patología de vía aérea de acuerdo a lo descrito. Pequeños nódulos cavitados del lóbulo superior derecho. Se sugiere considerar la posibilidad de infección por Mycobacteria noTBC.